Informe de TC de tórax
Hallazgos: Traquea y bronquios permeables. Vía venosa sin cambio posición. Persiste atelectasia en ambos lóbulos inferiores, de menor cuantía en este estudio y moderado derrame pleural bilateral. Han regresado en gran parte las opacidad de relleno alveolar y atelectasia de lóbulos superiores. Persiste un pequeño foco en la región posterior del LSI. No se observa neumotórax. Grandes vasos mediastínicos y corazón sin cambios. Derrame pericárdico sin variaciones. No se observan adenopatías hiliares o mediastínicas.
Impresión: Disminución de las atelectasias y de los focos de condensación pulmonar bilateral. Derrame pleural bilateral de similar cuantía que en el estudio anterior. Derrame pericárdico sin cambios.